Tomografía computada de tórax
Hallazgos: Árbol traqueo-bronquial principal permeable. Opacidades en vidrio esmerilado difusas bilaterales, con imágenes de condensación más confluentes en segmentos superiores de ambos lóbulos inferiores. Superficies pleurales sin alteraciones. Leve derrame pericárdico. Corazón de tamaño normal. Aorta de calibre normal. Tronco de la arteria pulmonar de 32 mm. Adenopatías paratraqueales inferiores y subcarinales de hasta 14 mm. Esqueleto torácico sin lesiones traumáticas ni infiltrativas evidentes. Pequeña hernia hiatal, sin signos de complicación. Imagen hipodensa renal derecha parcialmente visualizada.
Impresión diagnóstica: Extenso compromiso pulmonar bilateral, con hallazgos que plantean como primera posibilidad infección por germen oportunista. Considerar Pneumocistis jiroveci o Citomegalovirus, entre otros. Dilatación del tronco de la arteria pulmonar. Puede estar en contexto de hipertensión arterial pulmonar. Leve derrame pericárdico. Adenopatías mediastínicas.